TOMOGRAFÍA COMPUTADA DE TÓRAX

HALLAZGOS:
Árbol tráqueo-bronquial principal permeable. Grandes vasos mediastínicos de trayecto y calibre normal. Pulmones bien insuflados, con multiples opacidades en vidrio esmerilado difusas y blaterales, de predominio en zonas declive, que en el contexto de trauma, sugieren hemorragia alveolar difusa . No se observa derrame pleural. No se observa linfonodos mediastínicos aumentados de tamaño. Corazón de tamaño normal, sin derrame pericardico. Fractura de manubrio estarnal, de rasgo oblicuo completo sin desplazamiento. Fracturas simples de rasgo completo de arcos costales 2°, 3°, 4°,6°,9° izquierdos. Doble rasgo de fractura en arco costal izquierdo 5° . Neumomediastino leve cuantia.

IMPRESIÓN:
Las opacidades parenquimatosas en vidrio esmerilado podrían estar en el contexto de una hemorragia alveolar . Fracturas de manubrio esternal y arcos costales izquierdos 2°,3°,4°,6°,9° Fractura inestable de arco costal 5° a izquierda. Neumomediastino leve.